Hallazgos:
Árbol tráqueo-bronquial principal permeable. No se observa focos de condensación. No se identifica nódulos pulmonares mayores de 4 mm. Imagen quística pulmonar de 14 mm en el lóbulo superior derecho, inespecífica. No se observa derrame pleural ni neumotórax. Aumento de tamaño de las cámaras cardíacas derechas. No observo derrame pericárdico. Dilatación de la aorta descendente proximal, mide 40 x 41 mm. Ductus arterioso permeable, mide 17 mm de longitud por 9 mm de diámetro. El tronco de la arteria pulmonar es de calibre normal, mide 27 mm. Placas de ateroma parcialmente calcificadas en el arco aórtico. No se observa linfonodos hiliares ni mediastínicos aumentados de tamaño. Esqueleto torácico sin alteraciones significativas.

Impresión:
Sin evidencias de diseminación secundaria. Ductus arterioso permeable, asociado a dilatación de cámaras cardíacas derechas. Dilatación de aorta descendente proximal.